DESCRIPCIÓN DE HALLAZGOS: Examen limitado por artefacto de movimiento. Dos nódulos de 3,6 mm y 2 mm en el segmento anterior del lóbulo superior derecho, sin cambios con respecto a examen previo. Arbol traqueobronquial principal permeable. Grandes vasos mediastínicos de trayecto y calibre normal. Pulmones bien insuflados, sin sombras de condensación. No se observa derrame pleural. No se observa linfonodos mediastínicos aumentados de tamaño. Corazón de tamaño normal.
IMPRESIÓN: Control de Ca recto operado. Pequeños nódulos pulmonares de naturaleza indeterminada, sin cambios con respecto a examen previo.